TC DE TÓRAX
HALLAZGOS: Árbol tráqueo-bronquial principal permeable. Grandes vasos mediastínicos de trayecto y calibre normal. EL tronco de la arteria pulmonar mide 22 mm. Algunas placas de ateroma calcificadas a nivel del arco aortico. Pulmones bien insuflados, sin imágenes de condensación. No se observa derrame pleural. No se observa linfonodos mediastínicos aumentados de tamaño. Corazón de tamaño normal. Ascenso gástrico. Catéter venoso yugular derecho, con extremo en vena cava superior.
IMPRESIÓN: Control de ca esofágico operado, sin evidencia de diseminación intratoracica.